INFORME DE TC DE TÓRAX

HALLAZGOS:
Tráquea y bronquios permeables y de calibre normal. Parénquima pulmonar de estructura normal, sin nódulos. Superficies pleurales normales. La aorta ascendente mide 27 mm y la aorta descendente 20 mm. El tronco de la arteria pulmonar principal mide 23 mm. Corazón de tamaño normal. Pericardio sin alteración. Linfonodos mediastínicos normales.

IMPRESIÓN:
Examen sin hallazgos patológicos.